Hallazgos:
Tráquea y bronquios principales permeables. Impactaciones mucosas en bronquios segmentarios bilaterales. Atelectasias de aspecto cicatricial en ambos ápices pulmonares, con calcificaciones en su espesor, mayor a derecha. Atelectasias subsegmentarias del lóbulo medio, língula, y ambos lóbulos inferiores. No se observan focos de condensación pulmonar. Imágenes de de árbol en brote bilaterales de predominio en lóbulo medio, língula y ambos segmentos superiores de los lóbulos inferiores. Nódulos pulmonares bilaterales calcificados. Superficie pleural y pericardio sin alteraciones evidentes. Corazón aumentado de tamaño. Grandes vasos mediastínicos de trayecto y calibre normal. Ateromatosis aórtica y de vasos supraaórticos. No se identifican linfonodos mediastínicos ni hiliares mayores de 10 mm. Linfonodos hiliar izquierdo, mediastínicos, celíacos y del ligamento gastrohepático calcificados. Hernia hiatal con ascenso del fondo gástrico al tórax. Cambios degenerativos de la columna dorsal.

Impresión:
Signos de bronquiolitis de aspecto inflamatorio - Infeccioso. Atelectasias de aspecto cicatricial en ambos ápices. Atelectasias subsegmentarias bilaterales. Hernia hiatal.